Hallazgos:
Tráquea y bronquios principales permeables. No se identifican condensación ni nódulos pulmonares mayores de 3 mm. Superficies pleurales lisas. Corazón de tamaño normal. Pericardio sin alteraciones. No se identifica linfonodos mediastínicos aumentados de tamaño. Persiste el compromiso óseo difuso, caracterizado por lesiones osteolíticas, sin variaciones significativas respecto del estudio previo. Acuñamiento anterior del cuerpo vertebral de L1. Reservorio de quimioterapia en la región del pectoral izquierda, con catéter venoso en vena braquiocefálica izquierda.

Impresión:
Compromiso óseo difuso de su enfermedad de base, de similar extensión y magnitud respecto del estudio previo. Acuñamiento anterior del cuerpo vertebral L1.